Tomografía computada de tórax
Hallazgos: Árbol tráqueo-bronquial principal permeable. Tubo endotraqueal con extremo distal a 46 mm de la carina. Persiste condensación y atelectasia del lóbulo inferior izquierdo, el que actualmente presenta broncograma aéreo. Disminución de los focos de opacidades en vidrio esmerilado, persistiendo algunos pequeños focos en el lóbulo medio y en los segmentos basales medial, posterior y lateral del LID Derrame pleural de leve cuantía mayor a derecha. No se observa neumotórax. No se observa linfonodos mediastínicos aumentados de tamaño. Grandes vasos mediastínicos de trayecto y calibre normales. Corazón de tamaño normal, sin derrame pericárdico. Catéter venoso subclavio izquierdo con extremo distal en vena cava superior. Sonda en el lumen esofágico.
Impresión diagnóstica: Derrame pleural con predominio a derecha, de leve mayor cuantía que en examen previo. Condensación y atelectasia del lóbulo inferior izquierdo. Regresión parcial de las opacidades del parénquima pulmonar sugerentes de focos contusos previamente descritas.